HALLAZGOS:
Árbol tráqueo-bronquial principal permeable. Engrosamiento peribronquial con algunos focos pequeños de relleno alveolar hacia segmentos basales del LII. Patrón de atenuación en mosaico con elementos de atrapamiento aéreo en adquisición en espiración. No se observan nódulos mayores a 3 mm. Bandas atelectásicas en lóbulo medio y en lóbulo inferior izquierdo. Elevación del hemidiafragma izquierdo. No se observa derrame pleural. Aorta torácica de trayecto y calibre normal. Tronco de la arteria pulmonar y arterias interlobares de calibre aumentado. Mide hasta 36 mm a nivel de la bifurcación. Pequeña calcificación en rama derecha de la AP. No se observa linfonodos mediastínicos aumentados de tamaño. Corazón de tamaño normal. Esternotomía con suturas metálicas continuas. Incidentalmente dilatación de vía biliar extrahepática hasta 11 mm.

IMPRESIÓN:
Algunos focos de relleno alveolar en LII, compatible con antecedente de neumonia. Signos de bronquiolitis obliterante. Aumento del calibre del tronco de la arteria pulmonar, compatible con hipertensión pulmonar. Cambios post quirúrgicos en mediastino anterior. Incidentalmente dilatación de vía biliar extrahepática